Informe de TC de tórax

Hallazgos:
Árbol traqueo-bronquial principal permeable. Pulmones adecuadamente insuflados, sin imágenes de condensación ni nódulos sospechosos. Nódulo calcificado de 2 mm en el segmento lateral del lóbulo medio, benigno. Cisura accesoria en el lóbulo superior izquierdo. Leve enfisema pulmonar paraseptal y pequeñas imágenes quísticas aéreas en la periferia de los lóbulos superiores. Superficies pleurales y pericardio sin alteraciones. Corazón de tamaño normal. Grandes vasos mediastínicos de trayecto y calibre normales. No se observa adenopatías mediastínicas, hiliares ni axilares. Esqueleto torácico sin lesiones traumáticas ni infiltrativas. Aumento de tamaño de la glándula tiroides leve.

Impresión:
Sin evidencia de neoplasia torácica ni de compromiso secundario. Mínimo enfisema pulmonar. Bocio leve.